HALLAZGOS:
Control covid, TEP: Regular opacificación del territorio vascular pulmonar. No se observan defectos de llene en este control que sugieran trombos. Corazón normal. No se observan trombos intracavitarios. Vía venosa en vena cava superior sin trombos en su trayecto. Persisten las opacidades pulmonares con mayor condensación en el LID. Llama también la atención engrosamiento bronquial superior derecho e imágenes nodulares bilaterales que han aumentado, no son propias del covid y sugieren una infección sobreagregada. Linfonodos mediastínicos levemente aumentados de tamaño. Aumento de volumen en el plano profundo de las partes blandas de la pared torácica anterior e inferior ¿secundario al prono?

IMPRESIÓN DIAGNÓSTICA:
Sin evidencias de TEP actual. Mayor condensación inferior derecha, engrosamiento bronquial y nódulos sospechosos de una sobreinfección.